Informe de TC de tórax

Descripción de hallazgos:
Catéter de quimioterapia subclavio izquierdo con su extremo distal en vena cava superior. Árbol traqueobronquial principal de calibre conservado y permeable. Masa densa en el lóbulo inferior derecho, de bordes espiculados mide 38 x 20 mm de igual tamaño y características que en estudio previo, asociada a atelectasia subsegmentaria. No se identifica la aparición de nuevos nódulos pulmonares. No se observa derrame pleural ni neumotórax. Aorta torácica, arteria pulmonar y troncos arteriales supraaórticos de calibre normales. Pequeña calcificación parietal del arco aórtico. Corazón de tamaño normal, sin derrame pericárdico. Linfonodos paratraqueal superior derecho y subcarinal de hasta 8mm presentes en estudio previo. Lesiones osteoblásticas no expansivas ni destructivas de cortical en cuerpos vertebrales T1,T8 y T12, apófisis espinosa de T10, en esternón y 9°arco costal derecho.

Impresión:
Control de neoplasia pulmonar sin variaciones significativas respecto a estudio previo. Lesiones osteoblásticas vertebrales, costales y esternales. Ateromatosis cálcica aórtica.